Informe de TC de tórax
Descripción de hallazgos: Árbol tráqueo bronquial principal permeable. Las estructuras vasculares mediastínicas no presentan alteraciones. No se observa linfonodos mediastínicos aumentados de tamaño. Los pulmones se observan bien insuflados. No se observa foco de condensación. Pequeña densidad plana de 6 mm en el segmento anterior del lóbulo superior derecho, de aspecto benigno. Nódulo de 3,4 mm de diámetro en el segmento anterior del lóbulo superior derecho. Nódulo de 4,7 mm en el segmento superior del lóbulo inferior izquierdo. Nódulo de 4 mm en el segmento basal anterior medial del lóbulo inferior izquierdo.